Tomografía computada de tórax
Hallazgos: Árbol traqueo-bronquial principal permeable. No se observa focos de condensación ni nódulos pulmonares de carácter sospechoso. Enfisema centrolobulillar y paraseptal, predominantemente en los lóbulos superiores. Superficies pleurales y pericárdica sin alteraciones. Corazón de tamaño normal. Grandes vasos mediastínicos de calibre y trayecto normales. No se identifica linfonodos mediastínicos ni hiliares aumentados de tamaño. Esqueleto torácico sin lesiones infiltrativas evidentes. Cuerpo vertebral T5 con disminución de altura en la región anterior y media. No se observan procesos destructivos. Nódulo tiroideo hipodenso de 3 mm en el lóbulo izquierdo. Calcificaciones mamarias a derecha.
Impresión diagnóstica: Sin evidencias de diseminación torácica de primario conocido. Enfisema pulmonar.